Tomografía computada de tórax

Hallazgos:
Examen técnicamente adecuado, con buena opacificación de la arteria pulmonar y sus ramas. No se observan defectos de llene en las ramas de la arteria pulmonar compatibles con trombos. Tronco de la arteria pulmonar de 28 mm de diámetro. Corazón de tamaño normal, con relación VD/VI < 1. Posible trombo intracavitario en la orejuela izquierda. Grandes vasos mediastínicos de trayecto y calibre normal. Ateromatosis cálcica aórtica. No se observan linfonodos mediastínicos aumentados de tamaño. Pequeña cantidad líquido pericárdico. Moderado derrame pleural derecho con extensión intracisural y leve derrame pleural izquierdo. Tráquea y bronquios principales permeables. Atelectasias subsegmentarias en lóbulos inferiores y medio. A derecha impresionan de origen neoplásico. Esqueleto torácico sin lesiones traumáticas ni destructivas evidentes. Marcapasos en región subclavia izquierda, cables continuos con electrodos con extremos en aurícula y VD. Implantes mamarios sin alteraciones evidentes.

Impresión:
Examen sin evidencia de tromboembolismo pulmonar. Posible trombo intracavitario la orejuela izquierda. Se sugiere evaluar dirigidamente. Moderado derrame pleural derecho y leve derrame pleural izquierdo. Tráquea y bronquios principales permeables. Atelectasias subsegmentarias en lóbulos inferiores y medio. A derecha impresionan de origen neoplásico.